Tomografía computada de tórax
Hallazgos: Arbol traqueobronquial principal permeable, con calcificaciones parietales en bronquios fuente, lobares y segmentarios. Parénquima pulmonar con patrón difuso central y periférico caracterizado por retículo intralobulillar, bronquiolectasias y opacidad en vidrio esmerilado, sin gradiente ápico-basal evidente. No se observa panalización. No se observan focos de condensación ni nódulos pulmonares mayores a 3 mm. Superficies pleurales sin alteraciones. El tronco de la arteria pulmonar mide 34 mm. Resto de los vasos mediastínicos de calibre normal. Corazón levemente aumentado de tamaño. Pericardio sin alteraciones. No se observan linfonodos mediastínicos mayores a 10 mm. Cambios degenerativos en columna dorsal.
Impresión: Enfermedad pulmonar difusa con elementos de fibrosis, con patrón no consistente con UIP. Dilatación tronco arteria pulmonar, sin embargo carece de valor predictivo de hipertensión pulmonar en pacientes con enfermedad pulmonar difusa. Corazón levemente aumentado de tamaño. Cambios degenerativos en columna dorsal.